TC de tórax
Descripción de hallazgos: Árbol traqueo-bronquial principal permeable. Aumento de atenuación en vidrio esmerilado difuso bilateral parecheado, con discreto mosaicismo en segmentos superiores de los lóbulos inferiores, inespecífico. Focos de condensación de distribución peribroncovascular en lóbulo medio. No se observa nódulos pulmonares de carácter sospechoso. Leve engrosamiento septal periférico en el lóbulo superior derecho, pudiera ser secundario a radioterapia. Superficies pleurales y pericardio sin alteraciones. Corazón de tamaño normal. Grandes vasos mediastínicos de trayecto y calibre normales. Discreta ateromatosis aórtica. Adenopatías mediastínicas paratraqueal inferior e hiliar derechas de hasta 11 mm. No se observa adenopatías supraclaviculares ni axilares. Esqueleto torácico sin evidencia de lesiones traumáticas ni destructivas, con discretos cambios degenerativos multisegmentarios. Pequeña hernia hiatal por deslizamiento.
Impresión diagnóstica: Focos de condensación del lóbulo medio, que pueden ser de origen inflamatorio. Pequeñas adenopatías mediastínicas e hiliares derechas. Ateromatosis aórtica.